Hallazgos: Árbol traqueo-bronquial principal permeable. Algunas secreciones traqueales. Pulmones sin imágenes de condensación. Nódulos pulmonares sólidos de hasta 3 mm, p.ej. en el segmento superior del LII (imagen 156), en el segmento basal lateral del LII (imagen 226), en el segmento anterior del LSD (imagen 114) y en el segmento lateral del LM (imagen 207). Leve enfisema paraseptal bilateral, de predominio en región apical. Trazas de enfisema centroacinar. Atelectasias subsegmentarias lingulares. Superficies pleurales y pericardio sin alteraciones. Corazón de tamaño normal. Grandes vasos mediastínicos de trayecto y calibre normales. No se observan linfonodos mediastínicos ni axilares aumentados de tamaño. Mínima disminución de altura del cuerpo vertebral de T8. . Leve retrolistesis de L2.
Impresión: Pequeños nódulos pulmonares sólidos, de naturaleza indeterminada. Leve enfisema pulmonar.